Tomografía computada de tórax
Hallazgos: Árbol traqueo bronquial principal permeable. Nódulo triangular de 4 mm en el segmento lateral del lóbulo medio (im 72). No se identifican imágenes de condensación. Pleura y pericardio sin alteraciones. Corazón de tamaño conservado. Grandes vasos mediastínicos de calibre y trayecto conservado. El tronco de la arteria pulmonar mide 26 mm y el radio de la aorta mide 37 mm. No se identifican linfonodos mayores a 10 mm. No se observan lesiones óseas destructivas.
Impresión diagnóstica: Nódulo pulmonar derecho de 4 mm, sugerente de un linfonodo.